Tomografía computada de tórax
Hallazgos: Examen con artefacto de movimiento respiratorio. Vía aérea principal permeable. Nódulo de 3 mm en el segmento anteromedial del LII (imagen 86), sin cambios. Opacidad nodular de 8 mm en segmento basal anterior del LID (imagen 151), sin cambios. Ya no se observa el nódulo en segmento lateral del LM descrito en exámenes previos. Han aparecido opacidades en vidrio esmerilado peribroncovascular en el segmento anterior del lóbulo superior derecho (imagen 142), de aproximadamente 8 mm y en el segmento superior del lóbulo inferior derecho (imagen 46, serie 3) de 14 mm. Leve enfisema centroacinar y paraseptal. No se observa imágenes de condensación. Superficies pleurales y pericardio sin alteraciones. Corazón de tamaño normal. Grandes vasos mediastínicos de trayecto y calibre normales. Ateromatosis cálcica aórtica, coronaria y arteria subclavia derecha. Leve ascenso de la cúpula diafragmática izquierda, sin cambios. No se observa linfonodos mediastínicos ni axilares aumentados de tamaño. Esqueleto torácico sin lesiones infiltrativas ni traumáticas evidentes. Espondilosis dorsal. Reservorio de quimioterapia en región pectoral derecha, con extremo distal de su catéter en vena cava superior.
Impresión: Nódulos pulmonares inespecíficos, estables. Aparición de las opacidades focales en vidrio esmerilado en el pulmón derecho, pueden ser de origen inflamatorio. Leve enfisema pulmonar. Ateromatosis aortocoronaria y de arteria subclavia derecha.